Hallazgos:
Árbol traqueo-bronquial principal permeable. Extensas atelectasias subsegmentarias de predominio en lóbulos inferiores. Catéter tipo pigtail con extremo distal en receso costodiafragmárico izquierdo. Escaso derrame pleural izquierdo, asociado a atelectasias subsegmentarias bibasales de predominio a izquierda y en la língula. No observo masas pulmonares evidentes. Pequeños engrosamientos pleurales posterobasales izquierdos, inespecíficos. Derrame pericárdico leve, con espesor hacia anterior de 12 mm. Corazón de tamaño normal. Grandes vasos mediastínicos de trayecto y calibre normales. Placas de ateroma parcialmente calcificadas en la aorta en todos sus segmentos. Linfonodos mediastínicos aumentados en número, adenopatías subaórticas de hasta 11 mm y 8 mm hiliares derechas. Adenopatías paracardíacas de hasta 6 mm, y en la cadena mamaria interna izquierda de hasta 7 mm. Tiroides levemente aumentada de tamaño, con escasos nódulos bilaterales, el mayor de 11 mm a derecha. Cambios degenerativos de la columna dorsal. No se observa lesiones óseas traumáticas ni infiltrativas evidentes.

Impresión:
Mínimo derrame pleural izquierdo residual, pequeñas engrosamientos pleurales inespecíficos a izquierda. Pequeñas adenopatías para cardíacas y mamaria internas izquierda. Derrame pericárdico leve. Ateromatosis aórtica. Nódulos tiroideos bilaterales.